TC de tórax
Hallazgos: Respecto a examen previo persisten los signos de trombosis venosa superior con extensa circulación colateral principalmente por venas lumbares, mamarias, cervicales y vena acigos, secundaria a la obstrucción venosa. Actualmente no se observan imágenes sugerentes de trombos pulmonares. Grandes vasos mediastínicos sin cambios. Leve derrame pericárdico de menor cuantía que en examen previo. Persisten adenopatías supraclaviculares y mediastínicas sin cambios significativos. En región axilar derecha ha aparecido gran colección homogénea, con densidad líquida, de 50 x 51 mm, posiblemente postprocedimiento. Derrame pleural izquierdo, de similar cuantía que en examen previo. Se ha resuelto derrame pleural derecho. Atelectasia pasiva basal izquierda. Resto del parénquima pulmonar sin evidencia de condensación ni nódulos. Vía aérea central permeable.
Impresión: No hay evidencias de tromboembolismo pulmonar actual. Entensa trombosis venosa profunda superior sin cambios. Leve derrame pericárdico. Leve derrame pleural izquierdo de similar cuantía que en estudio anterior. Atelectasia pasiva basal izquierda. Adenopatías axilares, cervicales y mediastínicas, sin cambios. Colección liquida axilar derecha.